HALLAZGOS: Árbol traqueo-bronquial principal permeable. Pulmones adecuadamente insuflados, sin imágenes de condensación ni nódulos. Pequeña cantidad de líquido pleural en el ángulo cardiofrénico derecho en bolsillo de aproximadamente 4,3 x 2,8 cm. Corazón de tamaño normal. No se observa derrame pericárdico. Grandes vasos mediastínicos de trayecto y calibre normales. No se observan linfonodos mediastínicos aumentados de tamaño. Sin lesiones óseas traumáticas ni destructivas. Disminución difusa de densidad del parénquima hepático compatible con esteatosis.
IMPRESIÓN DIAGNÓSTICA: Pequeña cantidad de derrame pleural en ángulo cardiofrénico derecho.